TC de tórax

Descripción de hallazgos:
Árbol traqueo-bronquial principal permeable. Leve engrosamiento parietal bronquial difuso. Masa pulmonar central con epicentro en el lóbulo medio y extensión al lóbulo superior derecho, mide aproximadamente 92 x 60 mm en sus diámetros mayores. Hacia lateral la masa contacta ampliamente la superficie pleural parietal y de la cisura menor, con borramiento del tejido adiposo extrapleural; y hacia medial invade el hilio y el mediastino en la región paratraqueal inferior derecha y subcarinal, estenosando el bronquio principal derecho, disminuyendo de calibre el bronquio lobar inferior derecho y amputando los bronquios y mayoría de los vasos de los lóbulos superior derecho y medio. Cruza la línea media hasta contactar el aspecto posterior de la aorta ascendente, la tráquea y el bronquio principal izquierdo. Además determina disminución de calibre de la vena cava superior y compresión de la aurícula derecha. Se asocia a múltiples pequeños nódulos satélite. Conglomerado nodular sólido de aproximadamente 25 mm en el segmento apical del LSD, un nódulo sólido de 6 mm en el segmento posterior del LSD (imagen 106), y un nódulo parcialmente sólido de 11 mm en el segmento superior del LID (imagen 121). Persiste similar engrosamiento septal liso difuso bilateral, mayor en lóbulo medio y lóbulo superior derecho, asociado a tenue vidrio esmerilado difuso y otros focos periféricos parcheados en los lóbulos inferiores. Quistes aéreos subpleurales en el segmento basal posterior del LID, inespecíficos, sin cambios. Leve derrame pleural derecho de similar cuantía. No se identifica derrame pleural izquierdo ni neumotórax. Corazón de tamaño normal. Calcificación de arterias coronarias. No se identifica derrame pericárdico. Grandes vasos mediastínicos de trayecto y calibre normal. Ateromatosis aórtica parcialmente calcificada. Adenopatías prevasculares derechas, subaórticas y paratraqueales inferiores izquierdas de hasta 15 mm. Esqueleto torácico sin lesiones traumáticas ni infiltrativas evidentes. Aumento de tamaño tiroideo difuso, con nódulo hipodenso de 4 mm y calcificación en lóbulo derecho.

Impresión diagnóstica:
Masa pulmonar central derecha de aspecto neoplásico, con extensión hiliar y mediastínica según lo descrito, asociada a nódulos pulmonares satélite y otros nódulos pulmonares derechos. Engrosamiento septal derecho sin cambios, puede corresponder a edema o linfangitis carcinomatosa. Leve derrame pleural derecho de similar cuantía. Adenopatías mediastínicas bilaterales. Ateromatosis aortocoronaria. Bocio con pequeño nódulo a derecha.